TC de tórax
Descripción de hallazgos: Examen no gatilado debido a arritmia del paciente, lo que limita técnicamente el examen. Aorta torácica tortuosa y elongada. Iimagen con densidad de partes blandas de límites mal definidos entre la raíz de la aorta y la arteria pulmonar, que presenta realce tras la administración de contraste. Aparente engrosamiento del velo anterior de la válvula aórtica. Medidas de la aorta: Segmento Medida (mm) Anillo valvular aórtico 26 Porción sinusal 30 Unión sino-tubular 29 Aorta ascendente proximal 34 Aorta ascendente distal 35 Arco aórtico 36 Istmo 28 Aorta descendente 29 Aorta infradiafragmática 26 Aorta a la altura del tronco celíaco 25 Aorta a la altura de la arteria mesentérica superior 23 Aorta a la altura de las arterias renales 20 Aorta infrarrenal 20 Tronco de la arteria pulmonar de 28 mm de diámetro. Corazón aumentado de tamaño, principalmente a expensas de aurícula izquierda. Prótesis aórtica y mitral La arteria mesentérica superior en su tercio distal presenta una oclusión completa por un trombo asociado a dilatación, realce parietal y aumento de densidad del tejido adiposo adyacente Adenopatías paratraqueales derechas superiores e inferiores e izquierdas inferiores, subaórticas y subcarinales de hasta 13 mm. Linfonodo hiliar izquierdo de 8 mm. Leve derrame pleural izquierdo, con densidad cercana al agua y laminar a derecha. Árbol traqueo-bronquial principal permeable. Pulmones hipoinsuflados, sin imágenes de condensación ni nódulos sospechosos. Densidades centrolobulillares y en vidrio esmerilado mal definidas periféricas en el segmento posterior del lóbulo superior derecho. Bandas atelectásicas basales izquierdas. Esqueleto torácico sin lesiones. Esternotomía continua. Electrodos epicárdicos.
Impresión: Tejido de partes blandas perivascular en raíz aortopulmonar de aspecto inflamatorio y dudoso engrosamiento del velo anterior de la válvula aórtica que pueden estar en contexto de diagnostico de referencia. Adenopatías mediastínicas e hiliares izquierdas. Derrame pleural izquierdo leve y laminar derecho. Algunos signos inflamatorios bronquiales en el lóbulo superior derecho. Signos de embolia séptica de la arteria mesentérica superior.